Informe de TC de tórax
Hallazgos: Vía aérea central permeable. No se observan focos de condensación. Nódulos pulmonares de hasta 3 mm en lóbulo superior izquierdo (imágenes 95 y 118), en lóbulo inferior izquierdo (imagen 227) y en lóbulo medio (imagen 193), todos sin cambios.. No han aparecido nuevos nódulos. Superficies pleurales sin alteraciones. Corazón de tamaño normal. No se observa derrame pericárdico. Grandes vasos mediastínicos de calibre y trayecto normales. No se observa adenopatías mediastínicas ni axilares. Linfonodo hiliar derecho de 8 mm, sin cambios. Dos nódulos tiroideos derechos de hasta 8 mm, sin cambios. No se identifican lesiones óseas infiltrativas evidentes en esqueleto.
Impresión diagnóstica: Pequeños nódulos pulmonares estables. Resto sin cambios.